Informe de TC de tórax
Hallazgos: Árbol tráqueo-bronquial principal permeable. Grandes vasos mediastínicos de trayecto y calibre normal. Ateromatosis calcica aortica y coronaria. Pulmones hipoinsuflados, sin imágenes de condensación. Áreas en vidrio esmerilado difuso explicado por hipoinsuflación. Engrosamiento del intersticio axial. Escaso enfisema paraseptal y centroacinar. Derrame pleural bilateral mayor a derecha, asociado a atelectasia pasiva de segmentos posteriores. No se observa linfonodos mediastínicos aumentados de tamaño. Corazón de tamaño aumentado. Catéter venoso subclavio derecho, cuyo extremo distal se ubica en auricula derecha.
Impresión: Derrame pleural bilateral con atelectasia pasiva de segmentos posteriores. Engrosamiento del intersticio axial sugerente de congestión pulmonar. Cardiomegalia. Escaso enfisema paraseptal y centroacinar. Ateromatosis calcica aortica y coronaria.